Descripción de hallazgos: Vía aérea principal permeable. No se observa focos de condensación. Bandas atelectásicas bibasales. Nódulos pulmonares bilaterales de distribución al azar, de distintos tamaños (en número mayor a 10), los mayores de 9 mm en los lóbulos superiores. No se observa derrame pleural. Grandes vasos del mediastino permeables y de calibre conservado. Placas de ateroma parcialmente calcificadas parietales aórticas, en el arco se observa placas hipodensas de superficie ulcerada. Corazón de tamaño normal, no se observa derrame pericárdico. Glándula tiroides aumentada de tamaño y de densidad heterogénea. Linfonodos hiliares y mediastínicos de tamaño normal. Adenopatía axilar derecha 15 mm. Acuñamientos vertebrales dorsales medio e inferior, con pérdida del alineamiento del muro posterior a nivel de T12, por retropulsión de un segmento óseo del canal raquídeo.
Impresión diagnóstica: Nódulos pulmonares bilaterales sugerentes de implantes secundarios. Adenopatía axilar derecha. Ateromatosis aórtica, con placa de aspecto vulnerable en el arco aórtico. Aplastamientos vertebrales dorsales, con compromiso del canal raquídeo a nivel T12. Bocio.